Informe de TC de tórax

Hallazgos:
Árbol tráqueo-bronquial principal permeable. Signos de lobectomía inferior derecha. No se observa imágenes de condensación. Nódulo sólido en el segmento apicoposterior del LSI (imagen 83) de 16 mm (previamente 15 mm). Varios otros nódulos pulmonares sólidos de distribución aleatoria, no mayores de 6 mm, sin cambios significativos. Material de sutura metálica en relación al parénquima pulmonar basal derecho. Mínimo derrame pleural derecho residual, sin cambios. Superficie pericárdica sin alteraciones. Corazón de tamaño normal. Grandes vasos mediastínicos de trayecto y calibre normales. El tronco de la arteria pulmonar mide 23 mm. Ateromatosis aórtica. No se observa linfonodos mediastínicos aumentados de tamaño. Trombosis crónica de las venas yugular interna y braquiocefálica izquierdas. Nódulos tiroideos bilaterales, no presentan cambios. Esqueleto torácico sin lesiones de aspecto infiltrativo. Fracturas costales derechas antiguas de tercer y cuarto arco costal. Alambres de esternotomía continuos.

Impresión:
Lobectomía inferior derecha. Leve crecimiento de nódulo pulmonar del LSI. Los otros nódulos pulmonares no presentan cambios. Mínimo derrame pleural derecho. Trombosis crónica de venas yugular interna y braquiocefálica izquierdas. Nódulos tiroideos bilaterales, sin cambios.